Informe de TC de tórax
Descripción de hallazgos: Árbol traqueo bronquial principal permeable. No se identifican nódulos ni masas pulmonares. Cavidades cardíacas de tamaño normal. Aorta de trayecto y calibre habitual, con algunas calcificaciones parietales. No se observan adenopatías mediastínicas. Nódulo tiroideo del lóbulo izquierdo que mide 31 x 23 mm. Masa retroperitoneal izquierda heterogénea de 5adyacente a la aorta en íntimo contacto con el diafragma izquierdo , cara posterior del estómago y ángulo esplénico del colon, sin un claro plano de clivaje con estas estructuras, heterogénea, hipodensa, con escaso realce, que mide aproximadamente 5 cm en el eje transversal y 7 cm en el eje craneo caudal.
Impresión diagnóstica: Masa retroperitoneal izquierda. Nódulo tiroídeo izquierdo.